Informe de TC de tórax
Hallazgos: Árbol tráqueo-bronquial principal permeable. Pulmones adecuadamente insuflados, sin imágenes de condensación. Imagen nodular parcialmente calcificada, con morfología arboriforme de 6 mm en el segmento posterior del LSD, sin cambios significativos respecto de estudio previo (imagen 87). Dado su morfología considerar un foco de impactación mucosa, parcialmente calcificada. No han aparecido otros nódulos de aspecto sospechoso. Superficies pleurales y pericardio sin alteraciones. Corazón de tamaño normal. Grandes vasos mediastínicos de trayecto y calibre normales. Tronco de la arteria pulmonar de 24 mm de diámetro. No se observa linfonodos mediastínicos aumentados de tamaño. Esqueleto torácico sin lesiones destructivas evidentes.
Impresión: Nódulo calcificado derecho, indeterminado, sin cambios.